TC de tórax
Hallazgos: Árbol traqueobronquial principal permeable. Pulmones hipoinsuflados. No se identifican imágenes de condensación ni nódulos sospechosos. Retículo subpleural de ambos lóbulos inferiores en zonas declive, que desaparece parcialmente en posición de prono. Finas bandas atelectásicas subsegmentarias bibasales. Superficies pleurales y pericardio sin alteraciones. Corazón de tamaño normal. Grandes vasos mediastínicos de trayecto y calibre conservado. Mínima ateromatosis del arco aórtico y de vasos supraaórticos. No se identifican linfonodos mediastínicos aumentados de tamaño. Esqueleto torácico sin lesiones óseas de aspecto agresivo. Engrosamiento parietal de la unión gastroesofágica.
Impresión: Examen sin evidencia diseminación torácica. Engrosamiento parietal de la unión gastro-esofágica, en contexto de diagnóstico de derivación. Mínimo retículo subpleural en lóbulos inferiores, inespecífico.